TC de tórax
Hallazgos: Árbol traqueo bronquial Principal permeable, con algunas calcificaciones parietales en traquea, bronquios principales y lobares. No se observan focos de condensación ni nódulos de aspecto sospechoso en este control. Mínimo patrón reticular posterior bilateral no significativo. Pequeños quistes enfisematosos superiores Múltiples engrosamientos pleurales bilaterales, con calcificaciones, placas pleurales discontinuas y que comprometen también la superficie diafragmática. Corazón de tamaño normal. Vasos mediastínicos de calibre conservado. Placas ateromatosas cálcicas aórticas marginales. No se identifican linfonodos mediastínicos aumentados de tamaño. No se observa derrame pleural ni pericárdico. Varias imágenes líticas en plataformas vertebrales, con borde esclerótico que impresiona corresponder a nódulos de Schmorl.
Impresión: Signos de enfermedad pleural relacionada al asbesto.